Tomografía computada de tórax
Descripción de hallazgos: Examen técnicamente adecuado, con buena opacificación de la arteria pulmonar y sus ramas. No se observan defectos de llene en el árbol arterial pulmonar compatibles con trombos. Tronco de la arteria pulmonar de 23 mm de diámetro. Cámaras cardiacas de tamaño conservado, con relación VD/VI < 1. Grandes vasos mediastínicos sin alteraciones. No se observan linfonodos mediastínicos mayores de 10 mm. Superficies pleurales y pericardio sin alteraciones. Árbol traqueo-bronquial principal permeable. Múltiples focos en vidrio esmerilado, de bordes irregulares y con áreas de relleno alveolar ubicados en todos los lóbulos pulmonares, de predominio periférico . Condensación - atelectasia en los segmentos basales posteriores bilaterales de ambos lóbulos inferiores. Esqueleto torácico sin lesiones. Incidentalmente se identifican disminución de la densidad del parénquima hepático, sugerente esteatosis.
Impresión: Examen sin evidencias de tromboembolismo pulmonar. Hallazgos descritos son altamente sugerente de neumonía por covid-19.